TC de tórax
Hallazgos: Vía aérea principal permeable. Pequeño foco de condensación lingular. Persiste derrame pleural izquierdo, de discreta menor cuantía que en examen previo. Relleno alveolar y fenómenos atelectásicos en el lóbulo inferior izquierdo. No se observa neumotórax. Grandes vasos mediastínicos de calibre normal. Corazón de tamaño normal. Linfonodos hiliares izquierdos y paratraqueales inferiores izquierdos levemente aumentados de tamaño hasta 10 mm. Pequeños nódulos hipodensos tiroideos derechos.
Impresión: Leve derrame pleural izquierdo asociado a fenómenos atelectásicos del lóbulo inferior, de discreta menor cuantía que en examen previo. Foco de condensación lingular. Adenopatías mediastínicas e hiliares izquierdas sin variaciones.